TC de tórax

Hallazgos:
Severo neumotórax derecho, con leve desviación de las estructuras de la línea media hacia la izquierda. Vía aérea principal permeable, con secreciones en el lumen de la tráquea. Moderado enfisema pulmonar de predominio paraseptal, con bulas en las regiones apicales y anteriores de los lóbulos superiores de hasta 50 mm a izquierda. Atelectasia parcial del lóbulo inferior derecho. Vidrio esmerilado de aspecto hipoventilatorio en la periferia del lóbulo superior derecho. No se identifica nódulos sospechosos. Mínimo derrame pleural derecho. Grandes vasos mediastínicos de calibre normal. Extensas calcificaciones parietales aórticas, en troncos supraaórticos y las arterias coronarias. Corazón de tamaño normal. No se observa adenopatías mediastínicas. Hay algunos ganglios calcificados. Extenso enfisema de partes blandas de la pared toracoabdominal derecha. Tubo pleural derecho con extremo distal a nivel de la cisura mayor, rodeado de parénquima pulmonar. Esqueleto torácico sin lesiones de tipo infiltrativo. Algunos divertículos de colon transverso, sin signos de complicación.

Impresión:
Neumotórax derecho severo. Enfisema pulmonar buloso moderado bilateral. Ateromatosis aortocoronaria. Mínimo derrame pleural derecho. Enfisema de partes blandas toracoabdominal derecho.